Tomografía computada de tórax

Descripción de hallazgos:
Tráquea y bronquios de calibre en normal, permeables. No se identifican imágenes de condensación. No se han agregado nuevas lesiones nodulares pulmonares. Nódulos de 4 mm y de morfología triangular en lóbulo superior derecho (imagen 86), otro adosado a la cisura mayor derecha (imagen 183) y uno en língula (imagen 181), que pueden corresponder a linfonodos intrapulmonares, sin cambios. Nódulo de 5 mm en segmento superior del lóbulo inferior derecho (imagen 151), sin variación Nódulo calcificado también en segmento superior del lóbulo inferior derecho (149), sin cambios. Leve enfisema paraseptal y centroacinar estable. Superficies pleurales y pericardio sin alteraciones. Corazón de tamaño normal. Aorta con leve dilatación del segmento ascendente, con calibre de hasta 43 mm de diámetro. Presenta algunas placas ateromatosas parcialmente calcificadas en el cayado y aorta descendente. Linfonodos mediastínicos menores de 10 mm. Algunas pequeñas imágenes hipodensas en cuerpos vertebrales la mayoría subcondrales y algunas en cuerpo del esternón, sin cambios.

Impresión:
Nódulos pulmonares, estables. Leve enfisema pulmonar. Resto del estudio sin nuevos hallazgos.